Tomografía computada de tórax

Hallazgos:
Árbol tráqueo-bronquial principal permeable. Grandes vasos mediastínicos de trayecto y calibre normal. Finas bandas atelectásicas en los lobulos inferiores. Dos pequeños nodulos de 3 mm en el segmento superior del lobulo inferior izquierdo. No se observa derrame pleural. No se observa linfonodos mediastínicos aumentados de tamaño. Corazón de tamaño normal. Linfonodos axilares bilaterales aumentados de tamaño, el mayor de 2,5 cm de diametro

Impresión:
Adenopatías axilares Pequeños nódulos pulmonares de naturaleza indeterminada.